Hallazgos:
Masa del mediastino anterior de 36 x 26 mm de diámetro, con densidad heterogénea, anterior al tracto de salida del ventrículo derecho con un adecuado plano de clivaje , sin cambios significativos en comparación a examen previo. No se observan otras lesiones mediastínicas. Tráquea y bronquios principales permeables, con secreciones en el bronquio principal derecho. Múltiples nódulos pulmonares bilaterales en ambos campos pulmonares, algunos de ellos de mayor tamaño que en examen previo, a modo de ejemplo un nódulo en el lóbulo inferior derecho mide 7 mm versus 3 mm en estudio previo (imagen 100), no se observan nuevos nódulos. Mínimo enfisema pulmonar. Atelectasias subsegmentarias bibasales. No se observa derrame pleural ni pericárdico. Corazón de tamaño normal. Aorta y arteria pulmonar de calibre normal. Reservorio de quimioterapia en la pared torácica superior derecha con el extremo distal del catéter en la vena cava superior. No se observan lesiones óseas destructivas.

Impresión diagnóstica:
Masa mediastínica anterior sin cambios significativos en comparación con examen previo. Múltiples nódulos pulmonares bilaterales subcentimétricos, algunos de ellos de mayor tamaño. Mínimo enfisema pulmonar. Atelectasias bibasales subsegmentarias.